TC DE TÓRAX

DESCRIPCIÓN DE HALLAZGOS:
Árbol traqueo bronquial principal permeable. No se observan imágenes de condensación ni nódulos en parénquima pulmonar. Superficie pleural y pericardio sin alteraciones. Corazón de tamaño normal. Grandes vasos del mediastino son de calibre y trayecto conservado. El tronco de la arteria pulmonar mide 22 mm. La raíz de la aorta mide 30 mm. Adenopatía subcarinal de 10 mm. Esqueleto torácico sin lesiones. Cálculo calcificado en vesícula biliar.

IMPRESIÓN:
Adenopatía mediastínica de aspecto indeterminado. Colelitiasis.